Hallazgos: Examen técnicamente adecuado, con buena opacificación de la arteria pulmonar y sus ramas. Defectos de llene central de la arteria pulmonar derecha que se extiende a las ramas segmentarias. Asimismo se observa también un defecto de llene completo de la rama segmentaria inferior izquierda que se extiende a sus ramas subsegmentarias y parcialmente hacia la rama segmentaria superior ipsilateral. Estos hallazgos se asocian a condensación de base pleural basal izquierda y leve derrame pleural. Atelectasia basal subsegmentaria derecha, Tronco de la arteria pulmonar de tamaño límite, mide 30 mm de diámetro. Cámaras cardiacas de tamaño conservado, con relación VD/VI > 1. Grandes vasos mediastínicos sin alteraciones. No se observan linfonodos mediastínicos aumentados de tamaño. Superficies pleurales y pericardio sin alteraciones. Árbol traqueo-bronquial principal permeable. Esqueleto torácico sin lesiones traumáticas ni infiltrativas evidentes. Como hallazgo incidental se observa lesión hipervascular de 14 mm en el segmento hepático VII
Impresión: Tromboembolismo pulmonar agudo bilateral , asociado a signos de sobrecarga ventricular derecha Infarto pulmonar izquierdo. Leve derrame pleural izquierdo. Lesión hipervascular en el segmento hepático VII que se sugiere correlacionar con antecedentes clínicos